Descripción de hallazgos:
Árbol traqueobronquial principal permeable. Focos de vidrio esmerilado parcheados de distribución predominantemente periférica que comprometen todos los lóbulos pulmonares, mayor en segmentos medios, que se asocian a pequeños focos de condensación periféricos y bandas parenquimatosas subpleurales, algunas en morfología en arcada en LID. No se observa derrame pleural ni pericárdico. Corazón de tamaño levemente aumentado a expensas de dilatación de cámaras derechas. Dilatación del tronco de la arteria pulmonar, mide 32 mm de diámetro. Restantes grandes vasos mediastínicos de calibre normal. No se observan linfonodos mediastínicos aumentados de tamaño. Pequeña hernia hiatal por deslizamiento. Reservorio de quimioterapia en región pectoral izquierda con extremo de catéter en vena cava superior. Esqueleto torácico sin lesiones de aspecto agresivo. Cambios degenerativos de la columna cérvico-dorsal.

Impresión:
Hallazgos altamente sugerentes de neumonía por COVID-19 en evolución, con algunas características imagenológicas descritas en neumonía en organización. En estas condiciones, sin evidencia de diseminación torácica. Leve dilatación de la arteria pulmonar y cavidades derechas, que pueden estar en contexto de hipertensión pulmonar.